Tomografía computada de tórax

Hallazgos:
Adecuada opacificación de la arteria pulmonar y sus ramas. No se han agregado imágenes en el árbol arterial pulmonar evaluables compatibles con trombos. Adecuada relación de las cámaras cardíacas ventriculares. Leve cantidad de líquido pericárdico, similar al estudio previo. Tronco de la arteria pulmonar de 37 mm, dilatado. Ha aumentado el derrame pleural bilateral, siendo de severa cuantía a izquierda y moderado a derecha, ambos con un signo de organización. Burbujas de gas en el espesor del derrame pleural izquierdo, desde donde se han retirado los drenajes pleurales. Pequeña colección y de gas en el espesor de las partes blandas de la pared torácica anterior izquierda, que pudiera estar en relación al sitio de salida del tubo de drenaje pleural. Persisten las áreas de engrosamiento pleural bilaterales, que han aumentado hacia los ápices pulmonares. El compromiso atelectásico pulmonar bilateral persiste similar, siendo algo mayor hacia los ápices pulmonares. El patrón nodular miliar asociado al engrosamiento de los septos bilaterales ya conocido, no ha variado significativamente. Resto del estudio no muestran cambios significativos consignar.

Impresión diagnóstica:
Examen sin signos de tromboembolismo pulmonar. Aumento del severo hidroneumotórax izquierdo conocido y del moderado derrame pleural derecho, ambos con signos de organización. Signos de hipertensión pulmonar. Pequeña colección en el espesor de las partes blandas de la pared torácica anterior izquierda, posiblemente en relación al recorrido del tubo pleural que se ha retirado. El patrón nodular miliar persiste sin cambios significativos. Resto del examen sin nuevos hallazgos.